Informe de TC de tórax

Descripción de hallazgos:
Árbol traqueo-bronquial principal permeable. Lobectomía inferior izquierda. No se observa alteración a nivel del muñón. Finas lesiones cicatriciales basales izquierdas. Nódulo calcificado de 4 mm en el lóbulo superior derecho segmento posterior. Nódulo de 6 mm en vidrio esmerilado en segmento apico posterior izquierdo del LSI (imagen 93). Nódulo sólido de 6 mm en segmento apicoposterior del LSI (imagen 124). Nódulo de 3,5 mm en vidrio esmerilado en segmentos apicoposterior del LSI (imagen 138). Todos ellos no han variado en comparación con examen previo. Superficies pleurales y pericardio sin alteraciones. Pequeña hernia diafragmática posterior derecha con contenido adiposo. Corazón de tamaño normal. Grandes vasos mediastínicos de trayecto y calibre normales. El tronco de la arteria pulmonar mide 25 mm, la aorta ascendente 34 mm y la descendente 26 mm. No se observan linfonodos mediastínicos aumentados de tamaño. Esqueleto torácico sin lesiones.

Impresión:
Nódulo pulmonar derecho calcificado de aspecto benigno. Nódulos pulmonares izquierdos sólidos y en vidrio esmerilado de naturaleza indeterminada, estables en tamaño. Lobectomía inferior izquierda.